Informe de TC de tórax
Hallazgos: Vía aérea principal permeable. No se observa focos de condensación. Opacidad nodular triangular paracisural derecha de 5 mm, que impresiona corresponder a linfonodo intrapulmonar. Nódulo pulmonar sólido de 5 mm en segmento basal anterior del lóbulo inferior derecho. No se observa derrame pleural. Superficies pleurales lisas. Grandes vasos mediastínicos de calibre conservado. Corazón de tamaño normal. Linfonodos mediastínicos de tamaño normal. Pequeña hernia hiatal por deslizamiento.
Impresión: Pequeño nódulo pulmonar derecho de naturaleza indeterminada.